Tomografía computada de tórax

Hallazgos:
Vía aérea principal permeable, con secreciones traqueobronquiales. Mosaico de perfusión pulmonar, con menor cantidad y calibre de vasos en las áreas de menor atenuación en el LM. No se observa nódulos sospechosos. Opacidades mal delimitadas en vidrio esmerilado peribronquiales en ambos lóbulos inferiores, y lóbulo medio. Pequeños nódulos calcificados de 3 mm en el LSD y en el segmento superior del LII, benignos. Bandas atelectásicas basales bilaterales. No se observa derrame pleural ni pericárdico. Corazón de tamaño normal. Ateromatosis cálcica de vasos coronarios. Grandes vasos mediastínicos permeables, de calibre normal. El tronco de la arteria pulmonar mide 23 mm. Ateromatosis aórtica y de vasos supraaórticos, con algunas placas ulceradas en la aorta descendente. No se observan linfonodos mediastínicos aumentados de tamaño. No se identifica lesiones óseas de aspecto infiltrativo.

Impresión diagnóstica:
Examen sin evidencia de diseminación torácica. Múltiples focos en vidrio esmerilado de predominio basal, sugerente de proceso inflamatorio - Infeccioso. Alteración de la vía aérea con patrón de bronquiolitis constrictiva. Ateromatosis aortocoronaria y de vasos supraaórticos.